TC de tórax
Hallazgos: Árbol tráqueo-bronquial principal permeable. Grandes vasos mediastínicos de trayecto y calibre normal. Diámetro de aorta ascendente de 23 mm, descendente de 19 mm y tronco arteria pulmonar de 19 mm. Pulmones bien insuflados sin nódulos. Foco de condensación pequeño de base pleural en el segmento apicoposterior de LSI. No se observa derrame pleural. Adenopatía en cadena mamaria derecha de 10 mm. Corazón de tamaño normal. Esqueleto toracico sin alteraciones.
Impresión diagnóstica: Foco de condensación periférico, puede estar en contexto inflamatorio-infeccioso. Adenopatía en cadena mamaria derecha.